Hallazgos:
Tubo en cavidad pleural ingresando por el quinto espacio intercostal con extremo distal en situación anteromedial, contactando la línea mediastínica anterior. Asocia leve enfisema las partes blandas de la pared torácica adyacente al sitio de pleurostomía. Leve neumotórax derecho asociado a leve cantidad de líquido pleural en el receso costofrénico posterior. Árbol traqueo-bronquial principal permeable. No se observan imágenes de condensación ni nódulos sospechosos. Tenue vidrio esmerilado en la periferia del aspecto posterior del lóbulo superior derecho y basal posterior en el lóbulo inferior derecho, posiblemente por algún grado de edema tras reexpansión o por hipoinsuflación. Bandas atelectásicas subsegmentarias bibasales, mayores en base pulmonar derecha. No se identifican bulas ni quistes aéreos significativos. Corazón de tamaño conservado. Pericardio sin alteraciones. Grandes vasos mediastínicos de trayecto y calibre normal. No se identifican linfonodos mediastínicos aumentados de tamaño. No se observan lesiones óseas traumáticas ni destructivas del esqueleto torácico. Cambios degenerativos de la columna dorsal.

Impresión:
Leve neumotórax derecho y mínimo derrame pleural. Estudio sin evidencias de quistes aéreos subpleurales. Tenues opacidades en vidrio esmerilado del pulmón derecho, que pudiera traducir algún grado de edema post expansión pulmonar.